Tomografía computada de tórax

Descripción de hallazgos:
Artefacto de movimiento respiratorio y adquisición en espiración, lo cual limita la interpretación del examen. En estas condiciones se observa: Árbol traqueo-bronquial principal permeable. Disminución de volumen de lóbulos inferiores y superiores, asociados a bandas atelectásicas bibasales. No se observan focos de condensación ni nódulos sospechosos. Derrame pleural bilateral leve a moderado, sin signos de loculación. Corazón de tamaño normal. No se observa derrame pericárdico. Gruesa calcificación del anillo de la válvula mitral. Grandes vasos mediastínicos de trayecto y calibre normales. Placas de ateromatosis coronaria y aórtica. Leve engrosamiento parietal difuso en esófago cervical. No se observan linfonodos mediastínicos aumentados de tamaño Nódulo tiroideo hipodenso izquierdo. Esqueleto torácico sin lesiones de aspecto agresivo. Cambios degenerativos vertebrales dorsales.

Impresión:
Derrame pleural bilateral leve. Ateromatosis aórtica y coronaria. Nódulo tiroideo izquierdo.